Informe de TC de tórax
Hallazgos: Examen técnicamente adecuado, con buena opacificación de la arteria pulmonar y sus ramas. Múltiples defectos de llene luminales compatibles con trombos en las ramas derecha e izquierda de la arteria pulmonar y en ramas segmentarias del lóbulo superior y medio a derecha, y del lóbulo superior, língula e inferior a izquierda. Tronco de la arteria pulmonar de 26 mm de diámetro. Cámaras cardiacas de tamaño conservado, con relación VD/VI > 1 y leve abombamiento del septo interventricular. Calcificaciones en arterias coronarias. Tenue ateromatosis aórtica y de ramas supra aórticas. Restantes grandes vasos mediastínicos sin alteraciones significativas. No se observan linfonodos mediastínicos aumentados de tamaño. No hay derrame pleural. Leve derrame pericárdico. Árbol traqueo-bronquial principal permeable. Engrosamiento bronquial difuso. Campos pulmonares con múltiples nódulos centrolobulillares, opacidades parenquimatosas, en vidrio esmerilado y en árbol en brote bilaterales, de predominio a derecha. Bronquiectasias, nódulos calcificados y opacidades retráctiles en ambos lóbulos superiores que impresionan de origen secuelar. No se identifican focos de condensación pulmonar. Esqueleto torácico sin lesiones traumáticas ni infiltrativas evidentes.
Impresión: Hallazgos compatibles con tromboembolismo pulmonar masivo bilateral, con signos de sobrecarga del VD. Leve derrame pericárdico. Los nódulos centrolobulillares, las opacidades parenquimatosas, en vidrio esmerilado y en árbol en brote impresionan estar en el contexto de un cuadro inflamatorio - infeccioso como primera posibilidad. Los restantes hallazgos descritos del parénquima pulmonar impresionan de origen secuelar. Ateromatosis aorto-coronaria y de vasos supra-aórticos.